TC de tórax

Hallazgos:
Tubo endotraqueal con extremo distal a 3.5 cms de la carina. Línea venosa subclavia izquierda, con extremo distal a nivel de la vena cava superior. Árbol tráqueo-bronquial principal permeable. Grandes vasos mediastínicos de trayecto y calibre normales, con algunas placas de ateroma calcificadas parietales aórticas. Moderado derrame pleural bilateral, mayor a derecha, sin cambios significativos respecto a examen previo. Es de baja densidad, con signos de loculación bilateral. No presenta realce pleural evidente. Leve neumotórax derecho de similar cuantía que en examen previo. No se observa neumotórax a izquierda. Focos de condensación bibasales de aspecto atelectásico, sin cambios significativos respecto a examen previo. No se observa linfonodos mediastínicos aumentados de tamaño. Corazón de tamaño normal. Aumento de volumen de los tejidos periarticulares esternoclaviculares derechos sin variaciones significativas. No se observa colecciones líquidas de la pared torácica

Impresión:
Moderado derrame pleural derecho e izquierdo con signos de loculación, asociado a focos de condensación bibasales, sin cambios significativos respecto a examen previos. Leve neumotórax derecho sin cambios significativos respecto a examen previo. Cambios inflamatorios esternoclaviculares derechos sin variaciones.